Informe de TC de tórax

Hallazgos:
Vía aérea principal permeable. Focos de vidrio esmerilado parcheados periféricos bilaterales de predominio basal, con mayor compromiso del lóbulo inferior izquierdo, donde se observa asociación con engrosamiento septal, constituyendo un patrón "en empedrado". No se observa condensaciones. Bandas parenquimatosas gruesas subpleurales en el segmento basal posterior del lóbulo inferior izquierdo. No se observa neumotórax ni derrame pleural. Grandes vasos mediastínicos de calibre normal. Corazón de tamaño normal, no se observa derrame pericárdico. Tampoco adenopatías. No se identificaron lesiones óseas de carácter agresivo.

Impresión:
Hallazgos altamente sugerentes de neumonía por Covid 19.